TOMOGRAFÍA COMPUTADA DE TÓRAX

HALLAZGOS:
Árbol tráqueo-bronquial principal permeable. Grandes vasos mediastínicos de trayecto y calibre normal. Calcificaciones parietales de arterias coronarias y aorticas. Pulmones bien insuflados, sin imágenes de condensación ni nódulos. No se observa derrame pleural. Engrosamiento pleural focal y nodular, de localización basal posterior izquierda, de aproximadamente 50 x 9 mm., con calcificaciones en su interior. No se observa linfonodos mediastínicos aumentados de tamaño. Corazón de tamaño normal. Cambios degenerativos e la columna dorsal.

IMPRESIÓN:
Placa pleural focal basal izquierda.